HALLAZGOS: Árbol traqueobronquial principal permeable. Imagen aérea anterior a la tráquea cervical ¿trayecto de tráqueostomía? Pulmones adecuadamente insuflados, sin imágenes de condensación. No identifico nódulo pulmonar de aspecto sospechoso. Pequeño opacidad subpleural en el lóbulo medio y otra en el segmento anterior del lóbulo superior izquierdo, de aspecto atelectásico y sin cambios (imagen 164 y 100 respectivamente). Superficies pleurales y pericardio sin alteraciones. Corazón de tamaño conservado. Calcificaciones en vasos coronarios. Grandes vasos mediastínicos de trayecto normal. La arteria pulmonar mide 30 mm de diámetro, con relación arteria pulmonar / aorta menor de 1. Aorta torácica con placas ateromatosas parcialmente calcificadas. No se observan linfonodos mediastínicos aumentados de tamaño. Esqueleto torácico sin lesiones destructivas evidentes. Cambios degenerativos en columna dorsal.
IMPRESIÓN DIAGNÓSTICA: Estudio sin evidencias de diseminación torácica de tumor primario conocido. Ateromatosis aortocoronaria.